HALLAZGOS: Tráquea y bronquios centrales permeables. Alteración de la vía aérea caracterizada por distorsión de lúmenes bronquiales a nivel segmentario. Presencia de algunas bronquiectasias cilíndricas en el lóbulo medio y la língula, y engrosamiento de las paredes bronquiales más evidentes en los lóbulos inferiores. También hay áreas de atrapamiento aéreo especialmente en segmentos inferior de la língula y medial de ambos lóbulos inferiores. Nódulo mixto con predominio de componente sólido adosado a la pleura en el segmento ápico-posterior del lóbulo superior izquierdo, de 13 mm con áreas radiolúcidas bien delimitadas en su interior. Nódulo sólido de 8 mm en el segmento basal posterior del lóbulo inferior derecho con broncograma aéreo. Enfisema pulmonar moderado de predominio en lóbulos superiores. Opacidades pulmonares retráctiles con gruesas calcificaciones en ambos lóbulos superiores. Adenopatías mediastínicas calcificadas paratraqueal inferior. Corazón globalmente aumentado de tamaño. Sonda marcapaso con extremo distal a nivel del ventrículo derecho. Voluminoso divertículo traqueal superior lateral derecho. Esófago torácico sin alteraciones. Aorta torácica con calcificación parietal.
IMPRESIÓN DIAGNÓSTICA: Nódulos pulmonares de aspecto sospechoso en lóbulo superior izquierdo e inferior derecho, se sugiere controlar con tomografía computada en seis semanas y de persistir considerarlos sospechosos de malignidad. Lesiones residuales de enfermedad granulomatosa antigua en ambos lóbulos superiores. Enfisema pulmonar. Alteración difusa de la vía aérea. Cardiomegalia.